TC de tórax
Hallazgos: Vía aérea principal permeable. Pulmones bien insuflados, sin imágenes de condensación. Pequeños nódulos calcificados menores de 2 mm en LSD, LM y segmentos superiores de ambos lóbulos inferiores. Nódulo sólido de 4 mm en segmento superior del lóbulo inferior izquierdo. No se observa derrame pleural. Grandes vasos mediastínicos de trayecto y calibre normal. Corazón de tamaño normal. No se observa derrame pleural. No se observa linfonodos mediastínicos aumentados de tamaño. Calcificaciones mamarias derechas.
Impresión: Nódulo pulmonar sólido del lóbulo inferior izquierdo de naturaleza indetermiada. Nódulos calcificados de aspecto benignos.